TC de tórax

Hallazgos:
Vía aérea central permeable. Trazas de enfisema. No observo imagen de condensación ni signos de enfermedad pulmonar intersticial. Atelectasia subsegmentaria lingular inferior, sin relevancia clínica. Las superficies pleurales, y el pericardio no muestran alteraciones. No hay adenopatías ni masas mediastínicas. El corazón y grandes vasos mediastino son de calibre y trayecto normal. No hay lesiones óseas destructivas.

Impresión diagnóstica:
Sin evidencia de diseminación torácica. Mínimo enfisema.